TC de tórax

Hallazgos:
Árbol traqueobronquial principal de calibre normal y permeable. No se identifican imágenes de condensación. Pequeño nódulo calcificado de 3 mm apical derecho. No se observa derrame pleural ni neumotórax. Aorta torácica, arteria pulmonar y troncos arteriales supraaórticos de calibre normales y permeables. Calcificaciones parietales aórticas y de arteria coronaria izquierda. Corazón de tamaño normal, sin derrame pericárdico. No se identifican linfoadenopatías.

Impresión diagnóstica:
Pequeño nódulo apical derecho de características benignas. Ateromatosis cálcica aórtica y de coronaria izquierda.